HALLAZGOS:
Tráquea y bronquios permeables. Escasas secreciones en la tráquea. Parénquima pulmonar de estructura normal, sin focos de condensación ni nódulos mayores de 3 mm. Bandas atelectásicas subsegmentarias en la língula. No se observa derrame o engrosamiento pleural. Grandes vasos del mediastino de trayecto y calibre conservado. Corazón de tamaño normal. Pericardio sin alteraciones. Linfonodos hiliares y mediastínicos de tamaño normal. No se observan adenopatías supraclaviculares o axilares. Pequeña hernia hiatal por deslizamiento. No se identifican lesiones óseas destructivas.

IMPRESIÓN:
Examen sin hallazgos significativos.